Tomografía computada de tórax
ANTECEDENTES CLÍNICOS: Control oncológico. Cáncer de colon operado el 2015. Se cuenta con exámenes último TC de tórax del 06/07/2017. HALAZGOS: Árbol traqueo-bronquial principal permeable. Pulmones sin imágenes de condensación, no se observan nódulos sospechosos. Catéter de quimioterapia con extremo distal en la vena cava superior. Superficies pleurales y pericardio sin alteraciones. Corazón de tamaño normal. Grandes vasos mediastínicos de trayecto y calibre normales. No se observan linfonodos mediastínicos mayores de 10 mm. Bocio leve. Esqueleto torácico sin lesiones traumáticas ni infiltrativas.
Impresión: Examen sin hallazgos sugerentes de diseminación torácica.